Informe de TC de tórax
Descripción de hallazgos: Árbol traqueobronquial principal permeable. Algunas secreciones traqueales y en bronquios fuente. No se observa focos de condensación. Trazas de enfisema centrilobulillar en el LSD. Nódulos pulmonares calcificados bilaterales, de hasta 3 mm, de carácter benigno. No se observa nódulos sospechosos. Derrame pleural bilateral leve, con densidad líquida. Grandes vasos mediastínicos de trayecto y calibre habitual. Corazón de tamaño normal, sin derrame pericárdico. Ateromatosis cálcica y no cálcica de vasos supraaórticos, aorta y arterias coronarias. No se observa linfonodos en el mediastino que midan más de 10 mm. Linfonodos de hasta 5 mm en cadenas mamarias internas. No se observa lesiones óseas de aspecto agresivo.
Impresión: Derrame pleural bilateral leve. Pequeñas adenopatías en cadenas mamarias internas. Ateromatosis aortocoronaria.